Hallazgos: Vía aérea central permeable. No identifico focos de condensación ni nódulos pulmonares sospechosos. Pequeño nódulo de 2 mm en lóbulo superior derecho, inespecífico. Pequeño foco de relleno alveolar en el aspecto basal lateral del lóbulo inferior derecho. Corazón de tamaño normal. Grandes vasos mediastínicos de calibre y trayecto conservados. Superficies pleurales y pericardio sin alteraciones. Linfonodos mediastínicos menores de 10 mm. Aumento difuso del tamaño de la glándula tiroides.
Impresión: Pequeño foco de relleno alveolar basal derecho, de aspecto inflamatorio. Bocio.